Hallazgos:
Aorta torácica en todos sus segmentos y porciones visualizadas de la aorta abdominal de calibre y trayecto conservados. Prótesis aórtica en aorta descendente con extremo proximal a nivel del origen de subclavia izquierda y a distal a nivel del cuerpo vertebral de D7. No hay signos de endoleak En este estudio no se observan signos de hematoma intramural ni flaps de disección en aorta torácica o segmentos visualizados de la aorta abdominal. Troncos supraaórticos permeables, sin signos de trombosis ni flaps de disección. Tronco de la arteria pulmonar de calibre normal, mide 25 mm Corazón de tamaño normal. No se observa derrame pleural ni pericárdico No se identifican adenopatías mediastínicas Árbol traqueo-bronquial principal permeable. No se identifican focos de condensación ni nódulos pulmonares sospechosos. Secuelas de fractura en los arcos costales sexto y séptimo derechos.

Impresión diagnóstica:
Prótesis en aorta descendente, sin signos de complicación Secuelas de fracturas costales derechas